Tomografía computada de tórax

Hallazgos:
Adecuado contraste de arteria pulmonar y ramas principales. No se observan defectos de llene sugerentes de trombos. Tronco de la arteria pulmonar de calibre normal, mide aproximadamente 28 mm. Corazón de tamaño conservado, con una relación VD-VI menor de 1. Aorta torácica de calibre conservado, con placas de ateroma parcialmente calcificadas. Linfonodos mediastínicos levemente aumentados de tamaño, sin cambios. Vía aérea principal permeable. Pulmones disminuidos de volumen, con marcado ascenso del hemidiafragma derecho. No se observan focos de condensación. Signos de enfermedad pulmonar difusa con fibrosis, sin variaciones significativas respecto a TC previas. No se observa panalización. No se observa derrame pleural ni neumotórax. Reservorio en pared torácica anterior izquierda con catéter con extremo en vena innominada. Pequeña hernia hiatal por deslizamiento. Múltiples lesiones focales hepáticas, compatible con implantes secundarios.

Impresión diagnóstica:
Examen sin evidencia de tromboembolismo pulmonar. Signos de enfermedad pulmonar difusa con fibrosis con patrón de posible UIP, sin cambios significativos respecto a estudio previo. Ateromatosis cálcica aórtica. Linfonodos mediastínicos levemente aumentados de tamaño.